Hallazgos:
Vía aérea principal permeable. Disminución de volumen del pulmón derecho. Ha aparecido engrosamiento septal liso bilateral, de probable origen congestivo. Las opacidades en vidrio esmerilado en el lóbulo superior izquierdo, actualmente son predominantemente condensantes, de distribución peribroncovascular y se han agregado algunos pequeños focos de condensación en el lóbulo superior derecho. Atelectasias subsegmentarias basal posterior y lateral del lóbulo inferior izquierdo. Se ha retirado el tubo pleural derecho y se han instalado dos nuevos tubos, ingresando por el séptimo y octavo espacios intersocostales ipsilaterales, con sus extremos distales en el tercio medio y ápice pulmonar respectivamente. Se ha instalado tubo pleural izquierdo ingresando por sexto espacio intrercostal, con recorrido intracisural y extremo distal en apice pulmonar. Disminución del hidroneumotórax derecho, actualmente de leve cuantía. Ha aparecido hidroneumotórax izquierdo, sin signos de loculación, con contenido líquido, de leve cuantía. Ha disminuido de tamaño la colección hidroaérea mediastínica de ubicación posterior, actualmente de contenido líquido y mal definida de aproximadamente 60 x 24 x 98 mm en sus ejes transverso, anteroposterior y cefalocaudal respectivamente. Cambios postquirúrgicos de esofagectomía, con ascenso gástrico al hemitórax derecho, con estómago distendido, con hipercaptación de la mucosa, con clip quirúrgico en la pared lateral. Corazón de tamaño normal. Resolución del derrame pericárdico. Grandes vasos mediastínicos permeables. Catéter venoso central yugular derecho con el extremo distal en la vena cava superior. Adenopatía posterior a la aurícula izquierda de 13 mm. Restante linfonodos mediastínicos prominentes, sin criterio de tamaño. Menor enfisema de las partes blandas torácicas, axilareres y cervicales inferiores derechas, asociado a cambios postquirúrgicos y a edema del tejido circundante. Resto sin cambios.

Impresión:
Leve hidroneumotórax derecho, de menor cuantía. Aparición de neumotórax izquierdo, configurando leve hidroneumotórax actual. Diminución de tamaño de la colección mediastínica. Neumonía multifocal con aumento del componente condensante y aparición de nuevos focos a derecha. Han aparecido signos de congestión pulmonar. Menor enfisema de las partes blandas torácicas y cervicales derechas. Resto sin cambios significativos que consignar.